TC de tórax

Hallazgos:
Árbol tráqueo bronquial principal permeable.. Pequeños nódulos supbleurales de alrededor de 3 mm., en el segmento anterior del lóbulo superior derecho, sin variaciones con respecto a tomografía previa. Pequeñas opacidades supbleurales en la base izquierdo, sin variaciones. Grandes vasos mediastínicos de calibre normal, permeables. No hay alteraciones pericárdicas. No se observa derrame pleural. Como hallazgo incidental se observa disminución de la densidad del parénquima hepático compatible con infiltración grasa.

Impresión diagnóstica:
Pequeños nódulos pulmonares periféricos sin cambios. Esteatosis hepática.